Hallazgos:
Árbol tráqueo-bronquial principal permeable. Banda parenquimatosa de aspecto residual en el lóbulo superior derecho. Disminución de volumen en el lóbulo medio asociado a un granuloma calcificado y leve enfisema, de aspecto secuelar. Banda atelectásica en la língula. Grandes vasos mediastínicos de trayecto y calibre normal. No se observa derrame pleural. No se observan adenopatías mediastínicas. Algunos linfonodos calcificados hiliares e interlobares del lóbulo medio, derechos. Corazón de tamaño normal. Algunas placas de ateromatosis calcificada en arco aórtico. No se identifican en lesiones óseas torácicas traumáticas o destructivas.

Impresión diagnóstica:
Atelectasia parcial del lóbulo medio y cambios cicatriciales. Atelectasia en el segmento lingular inferior.